Tomografía computada de tórax
Descripción de hallazgos: Se logra adecuada opacificación de la arteria pulmonar y sus ramas principales. No se identifican defectos de llene sugerentes de trombos. Tronco de la arteria pulmonar de calibre normal, mide 26 mm. Adecuada relación de las cámaras cardíacas, con VD/VI menor de 1. Pericardio fino, sin derrame. No se observa derrame pleural. Vía aérea central principal permeable. Engrosamiento de los bronquios de predominio en lóbulos inferiores, con imágenes de impactación mucosa bilaterales, algo mayores en ambos lóbulos inferiores, lóbulo medio y língula. Se asocia la presencia algunas opacidades nodulares y focos peribronquiales en vidrio esmerilado en lóbulos inferiores y língula inferior, con otro pequeño foco de relleno alveolar en el segmento basal posterior izquierdo. No identifico adenopatías mediastínicas. Esqueleto torácico sin lesiones agresivas evidentes.
Impresión diagnóstica: Estudios sin evidencia de tromboembolismo pulmonar. Opacidades en vidrio esmerilado bilaterales y foco de relleno alveolar basal posterior izquierdo, sugerentes de un proceso infeccioso-inflamatorio en evolución.